Hallazgos:
Árbol tráqueo-bronquial principal permeable. Bandas atelectásicas bibasales. Nódulo de 2mm en el segmento basal antero medial del lóbulo inferior izquierdo y nódulo de 2 mm paracisural en el segmento anterior del lóbulo superior derecho, sin cambios con respecto a estudio previo. Grandes vasos mediastínicos de configuración y calibre normal. No se observa derrame pleural ni neumotórax. Linfonodos mediastínicos de tamaño dentro de límites normales. Corazón de tamaño normal. Pequeña hernia diafragmática posterior derecha que contiene solo tejido adiposo. No se observan lesiones del esqueleto torácico.

Impresión:
Pequeños nódulos pulmonares benignos (sin crecimiento en mas de 2 años). Sin evidencias de enfermedad pulmonar intersticial.